TOMOGRAFÍA COMPUTADA DE TÓRAX
Antecedentes clínicos de Ca de cuerpo uterino. Opacidades pulmonares en control. Tabaquismo activo. Se dispone de tomografía computada previa del 20 de agosto del 2018 para comparar. Hallazgos. Tráquea y bronquios principales de bifurcación de calibre normal, permeables. Leve engrosamiento de la pared bronquial bilateral. Discretos nódulos centrolobulillares con densidad en vidrio esmerilado en ambos lóbulos superiores. Nódulo irregular peribroncovascular con áreas sólidas asociado a dilatación bronquial en su interior de 13 mm ubicado en el segmento posterior del lóbulo superior derecho, que no ha variado de tamaño respecto del control previo. Nódulos subsólido en vidrio esmerilado en segmentos anterior y apical del lóbulo superior derecho, así como el lóbulo medio adyacente a banda atelectásica subsegmentaria a nivel del lóbulo inferior izquierdo, que no han variado de tamaño significativamente respecto al control previo. Trazas de enfisema pulmonar centrolobulillar en lóbulos superiores. No se han agregado nuevas lesiones nodulares pulmonares. No hay evidencia derrame pleural. Corazón de tamaño y configuración normales. Arteria pulmonar de calibre normal. Aorta de calibre y trayecto normales, con placas de ateroma hipodensas parcialmente calcificadas en las paredes. Tronco vasculares supraaórticos sin variación. No se han agregado adenopatías mediastínicas ni axilares. Pared del tórax sin lesiones. No se han agregado lesiones óseas destructivas. Cambios degenerativos de la columna dorsolumbar asociado a leve escoliosis. Discreta hernia hiatal y engrosamiento suprarrenal izquierdo sin cambios. Tendinopatía cálcica periarticular ambos hombros, sin variación
IMPRESIÓN: Nódulo irregular sólido y subsólido en lóbulo superior derecho de aspecto sospechoso de una lesión neoplásica y sin cambios en el control. Nódulos subsólidos persistentes bilaterales, que no han variado respecto del control previo.